INFORME DE TC DE TÓRAX
HALLAZGOS: Examen técnicamente adecuado, con buena opacificación de la arteria pulmonar y sus ramas. No se observa defectos de llene en el árbol arterial pulmonar compatibles con trombos. Tronco de la arteria pulmonar de 26 mm de diámetro. Cámaras cardiacas de tamaño conservado, con relación VD/VI < 1. Restantes vasos mediastínicos de calibre conservado. Placas de ateroma calcificadas en las arterias coronarias, aorta y en el origen de los vasos supra-aórticos. No se observa linfonodos mediastínicos aumentados de tamaño. Derrame pleural laminar bilateral. Árbol traqueo-bronquial principal permeable. Atelectasias bibasales. Nódulos sólidos de 3 mm en los segmentos ápico-posterior del LSI (imagen 128) y apical del lóbulo superior derecho (imagen 100). No se observa imágenes de condensación ni neumotórax. Esqueleto torácico sin lesiones infiltrativas.
IMPRESIÓN: Examen sin evidencias de tromboembolismo pulmonar. Pequeños nódulos pulmonares bilaterales de naturaleza indeterminada. Ateromatosis aorto-coronaria.